Tomografía computada de tórax

Hallazgos:
Adecuado contraste de la arteria pulmonar y sus ramas, no se identificaron defectos de llenado que sugieran trombos. Tronco de la arteria pulmonar de calibre normal. Corazón de tamaño normal, no se observa derrame pericárdico ni trombos intracavitarios. Aorta torácica de calibre normal. No se observa derrame pleural. Adenopatías cervicales inferiores, supraclaviculares y axilares bilaterales de hasta 21 mm en la región axilar derecha. Vía aérea principal permeable. No se observa focos de condensación ni nódulos pulmonares de carácter sospechoso. Sin lesiones óseas de carácter agresivo.

Impresión:
Sin evidencias de tromboembolismo pulmonar. Adenopatías axilares y supraclaviculares.